Hallazgos: Vía aérea principal permeable. Opacidades de relleno alveolar bilaterales, de predominio central y distribución parcheada, mayor en lóbulos superiores, asociadas a vidrio esmerilado circundante. También se observa vidrio esmerilado parcheado periférico en los lóbulos superiores. Patrón nodular y micronodular bilateral difuso, de distribución al azar. Imágenes quísticas de hasta 9 mm en el segmento apical del lóbulo superior derecho. Atelectasias bibasales. Leve engrosamiento septal bilateral. No se observa derrame pleural. Contornos pericárdicos sin alteraciones. Corazón de tamaño normal. Calcificaciones coronarias. Grandes vasos mediastínicos de calibre y trayecto normal. El tronco de la arteria pulmonar mide 25 mm y la aorta ascendente mide 31 mm. Calificaciones aisladas de pared de arco aortico. Sin linfonodos mediastínicos de más de 10 mm de diámetro menor. Linfonodos hiliares bilaterales de hasta 13 mm. Esqueleto torácico sin alteraciones destructivas. Catéter central derecho con extremo distal en vena cava superior. Sonda enteral avanzada a estómago. Linfonodos retroperitoneales y mesentéricos de hasta 8 mm.
Impresión: Compromiso pulmonar multifocal caracterizado por condensaciones, vidrio esmerilado y nódulos, que puede corresponder a patología infecciosa en contexto clínico del paciente. Considerar gérmenes oportunistas. Adenopatías hiliares.